Informe de TC de tórax

Hallazgos:
El presente examen presenta cambios postquirúrgicos de esternotomía media, observando a nivel del mediastino prevascular, un aumento de la atenuación de la grasa asociado a burbujas de gas y una coleccion en la región retroesternal y subxifoidea lateralizada a derecha, de aspecto hemático, sin sangrado activo, que mide 18 x 16 x 81 mm de diámetro transverso, anteroposterior y longitudinal. Tubos de drenaje pleural bilaterales con extremos distales en la cavidad pleural anterior, asociados a hidro - neumotórax bilateral de leve cuantía. Tubo de drenaje mediastínico, con extremo distal en situación peri aorta ascendente. Además se aprecian ambos cables de marcapasos epicárdicos in situ. Catéteres venosos centrales yugular derecho y subclavio izquierdo con extremo distal en vena cava superior. Pulmones poco insuflados, presentan atelectasias de los segmentos basales y posteriores de manera bilateral. Válvula protésica en posición aórtica. La aorta ascendente, arco aórtico y descendente intratorácica de diámetro normal, con algunas placas ateromatosas calcificadas en su trayecto, no significativas. Arteria pulmonar permeable, de calibre conservado. Corazón de tamaño normal. Aerobilia que ya era evidente en estudio de abdomen de 2017.

Impresión:
Cambios postquirúrgicos de esternotomía media y de reemplazo valvular aórtico. Colección hemática retroesternal y subxifoidea, lateralizada a derecha, sin signos de sangrado activo. Hidroneumotórax bilateral leve.